INFORME DE TC DE TÓRAX
DESCRIPCIÓN DE HALLAZGOS: Tráquea y bronquios principales permeables, de calibre conservado. Condensación de segmentos basales del lóbulo inferior izquierdo, asociado a leve engrosamiento de los septos interlobulillares. Leve neumotórax izquierdo, con tubo pleural bien posicionado en tercio superior de hemitórax ipsilateral. Derrame pleural laminar izquierdo. Grandes vasos mediastínicos de calibre conservado. La arteria pulmonar mide 23 mm, la aorta ascendente 28 mm y la descendente 23 mm. No se observan linfonodos mediastínicos, hiliares ni parietales aumentados de tamaño. Corazón de tamaño normal. Pericardio sin alteraciones. Prótesis metálica con extremo proximal en tercio inferior del esófago y extremo distal en antro gástrico. Estructura ósea sin alteraciones.
IMPRESIÓN DIAGNÓSTICA: Leve neumotórax izquierdo. Condensación basal izquierda. Leve derrame pleural izquierdo.